Tomografía computada de tórax

Hallazgos:
Vía aérea traqueo bronquial principal permeable. No se observan imágenes de condensación ni nódulos intraparenquimatosos. Atelectasias subsegmentarias bibasales de similar característica que en estudio previo. Enfisema centrolobulillar en lóbulos superiores sin cambios. Corazón de tamaño normal. Grandes vasos mediastínicos de calibre conservado, permeables. No se observan adenopatías mediastínicas. Reservorio de quimioterapia, sobre músculo pectoral mayor derecho y catéter venoso central con extremo distal insinuado en vena cava superior. T7 con lesión osteolítica, asociado a calcificaciones, de similar compromiso que en estudio previo. Barras de fijación con tornillos transpediculares en la columna dorsal. La lesión infiltrativa que compromete la mitad izquierda del manubrio esternal es de mayor tamaño, determinando aumento de volumen de la pared torácica, mide 37 mm, en estudio previo mide 27 mm. La lesión mal definida en el quinto arco costal derecho, ha aumentado de volumen y produce importante aumento de partes blandas hacia la pleura y hacia el tejido celular subcutáneo. La lesión actualmente mide 90 mm de largo y previamente media 30 mm de largo. Componente de partes blandas con calcificaciones en la región escapular izquierda. También se observan lesiones costales bilaterales de similar características.

Impresión:
Múltiples lesiones óseas compatibles con implantes secundarios, de mayor número y tamaño que en estudio previo.